TC DE TÓRAX

DESCRIPCIÓN DE HALLAZGOS:
Árbol tráqueo-bronquial principal permeable. El nódulo solido espiculado del LII ha desaparecido, observándose solo una opacidad en vidrio esmerilado residual de 11 mm (imagen 277). Nódulo sólido de 6 mm en el segmento basal anteromedial del LII (imagen 267), sin cambios. Bandas atelectásicas subsegmentarias en los lóbulos inferiores, Corazón de tamaño normal. Stent coronario. No se observan linfonodos mediastínicos aumentados de tamaño. Imagen exofítica en el polo superior del riñón derecho de hasta 40 mm, y contenido líquido, sin cambios. Nefrolitiasis no obstructiva de 3 mm a derecha y 1,5 mm a izquierda.

IMPRESIÓN:
Remisión del nodulo del LII, lo que sugiere etiología inflamatoria. Nódulo solido de naturaleza indeterminada en el mismo lóbulo, estable en tamaño.